TC DE TÓRAX

HALLAZGOS:
Examen técnicamente adecuado, con buena opacificación de la arteria pulmonar y sus ramas. No se observan defectos de llene en el árbol arterial pulmonar compatibles con trombos. Tronco de la arteria pulmonar de 30 mm de diámetro. El resto de los grandes vasos mediastínicos presenta trayecto y calibre normales. Ateromatosis aórtica. Cámaras cardiacas de tamaño conservado, con relación VD/VI < 1. No se observan linfonodos mediastínicos aumentados de tamaño. Superficies pleurales y pericardio sin alteraciones. Árbol traqueo-bronquial principal permeable. No se observan imágenes de condensación ni nódulos. Opacidades reticulares subpleurales posteriores, probablemente por hipoventilación. Atelectasia subsegmentaria lingular. Esqueleto torácico sin lesiones.

IMPRESIÓN:
Examen sin evidencias de tromboembolismo pulmonar. Resto sin modificaciones significativas.